TC DE TÓRAX

DESCRIPCIÓN DE HALLAZGOS:
Árbol traqueo bronquial principal permeable. No se observan focos de condensación. Nódulos pulmonares bilaterales de igual tamaño y número respecto a examen previo. El mayor de ellos mide 12 mm en el segmento basal posterior del lóbulo inferior derecho (Imagen 115). Bandas atelectásicas subsegmentarias bi basales. Corazón de tamaño normal. Superficies pleurales y pericardio sin alteraciones. Grandes vasos mediastínicos de calibre y trayecto habitual. Ateromatosis cálcica aórtica y supraaórtica. No se observan linfonodos mediastínicos ni hiliares mayores a 10 mm. Esqueleto torácico sin lesiones destructivas. Hernia hiatal por deslizamiento. Hernia diafragmática derecha con contenido adiposo posterior. Nódulos tiroideos sin cambios. Reservorio de quimioterapia en subcutáneo pectoral derecho, con extremo distal en aurícula derecha.

IMPRESIÓN DIAGNÓSTICA:
Nódulos pulmonares bilaterales, sin cambios significativos respecto a examen previo.